Tomografía computada de tórax
Hallazgos: Vía aérea principal permeable. Leve engrosamiento difuso de las paredes bronquiales. No se observa focos de condensación ni nódulos pulmonares de carácter sospechoso. Tampoco derrame pleural. Tiroides aumentada de tamaño, con nódulos pequeños hipodensos bilaterales y dos nódulos grandes dependientes del istmo, heterogéneos que se extienden al mediastino prevascular, de hasta 25 mm. Grandes vasos mediastínicos permeables y de calibre conservado. Placas de ateroma calcificadas parietales aórticas y en el origen de los troncos supraaórticos. Corazón de tamaño normal. Calcificaciones en arterias coronarias. No se observa derrame pericárdico. No se identificaron adenopatías. Sin lesiones óseas de carácter agresivo. Pequeñas lesiones focales hipodensas en el segmento hepático IV aspecto quístico.
Impresión diagnóstica: Bocio nodular. Ateromatosis aortocoronaria.